Hallazgos: Árbol tráqueo-bronquial principal permeable. Arteria subclavia derecha aberrante. Numerosos nódulos pulmonares calcificados, no mayores de 2 a 3 mm de diámetro. No se observa derrame pleural. No se observa linfonodos mediastínicos aumentados de tamaño. Corazón de tamaño normal.
Impresión diagnóstica: Nodulos pulmonares calcificados milimétricos, de aspecto benigno posiblemente secuela de neumonia por varicela. Arteria subclavia derecha aberrante (variante anatómica).